TC de tórax

Hallazgos:
Examen técnicamente adecuado, con buena opacificación de la arteria pulmonar y sus ramas. Se observa defecto de llene compatible con trombo que se extiende desde rama segmentaria del LID hacia ramas del segmento basal posterior derecho. Tronco de la arteria pulmonar de 24 mm de diámetro. Relación VD/VI menor a 1. Ambos valores en rango normal. Grandes vasos mediastínicos de calibre normal. Se observa placa de ateroma calcificado en arco aórtico. No se observan linfonodos mediastínicos aumentados de tamaño. Corazón de tamaño normal. Superficies pleurales y pericardio sin alteraciones. Árbol traqueo-bronquial principal permeable. Pulmones bien insuflados, sin imágenes de condensación. Pequeño nódulo subpleural calcificado a nivel del segmento superior del LII. Pequeñas bandas de aspecto atelectásico subsegmentarias basales bilaterales.

Impresión:
Tromboembolismo pulmonar de rama segmentaria del lóbulo inferior derecho, sin signos de hipertensión pulmonar ni sobrecarga ventricular. Pequeño nódulo subpleural izquierdo de naturaleza benigna. Pequeñas bandas de aspecto atelectásico subsegmentarias basales bilaterales Ateromatosis cálcica a nivel del arco aórtico.